Informe de TC de tórax

Descripción de hallazgos:
Tráquea y bronquios principales permeables. Pulmones adecuadamente insuflados. No se observan focos de condensación. Pequeñas atelectasias en zonas de declives de los lóbulos inferiores. Nódulo de 3 mm en el LSD (imagen 52). Nódulo de 3 mm en segmento anterior del lóbulo superior derecho (Imagen 56), y otro de 3 mm en segmento superior del lóbulo inferior izquierdo (Imagen 59). Pleura y pericardio normales. Corazón de tamaño normal. Grandes vasos mediastínicos de calibre y trayecto conservado. Linfonodo paratraqueal inferior derecho redondeado, de hasta 9 mm en su eje menor. Resto de linfonodos mediastínicos e hiliares de aspecto y tamaño normal. Hemangioma en cuerpo vertebral de T7. Esqueleto torácico sin lesiones traumáticas ni infiltrativas evidentes.

Impresión diagnóstica:
Nódulos pulmonares menores a 4 mm, de naturaleza indeterminada.